Tomografía computada de tórax

Hallazgos:
Traquea y bronquios principales permeables y de calibre conservado. Derrame pleural bilateral mayor a izquierda, asociado a condensación sub pleural en el lóbulo inferior. Se observan imágenes sugerentes de condensación neumónica. No observo signos de edema pulmonar. Grandes vasos de configuración y calibre conservado. Ateromatosis aórtica y de arterias coronarias. Corazón de tamaño normal. Leve engrosamiento pericárdico. Linfonodos hiliares y mediastínicos de tamaño normal. Lipomatosis mediastínica. Catéter venoso con extremo en vena innominada.

Impresión diagnóstica:
Derrame pleural bilateral mayor a izquierda, asociado a condensación basal subpleural izquierda. Ateromatosis aórtica y de arterias coronarias.